TC DE TÓRAX
DESCRIPCIÓN DE HALLAZGOS: Árbol traqueo-bronquial principal permeable. No se observa imágenes de condensación ni nódulos sospechosos. Fino retículo intralobulillar periférico en los lóbulos inferiores en el lóbulo superior derecho, sin panalización ni bronquiectasias por tracción. Superficies pleurales y pericardio sin alteraciones. Corazón de tamaño normal. Grandes vasos mediastínicos de trayecto y calibre normales. Ateromatosis del arco aórtico, aorta descendente y vasos supraaórticos. No se observa linfonodos mediastínicos aumentados de tamaño. Esqueleto torácico sin lesiones traumáticas ni infiltrativas evidentes. Nódulo tiroideo derecho hipodenso de 8 mm.
IMPRESIÓN: Signos de enfermedad pulmonar intersticial leve. Ateromatosis de aorta y vasos supraaórticos. Pequeño nódulo tiroideo derecho.